TOMOGRAFÍA COMPUTADA DE TÓRAX
HALLAZGOS: Árbol tráqueo-bronquial principal permeable. Grandes vasos mediastínicos de trayecto y calibre normal. Tronco de arteria pulmonar mide 27 mm. Corazón de tamaño normal. Pulmones bien insuflados, sin imágenes de condensación. Atelectasias lineales en segmento medial de lóbulo medio y segmento inferior de língula. Nódulo de 2 mm en segmento apical de LSD, de 2 mm en segmento posterior de LSD. Nódulo de 4 mm en el segmento anteromedial del LII. Linfonodo intracisural en cisura mayor de pulmón izquierdo. No se observa derrame pleural. No se observa linfonodos mediastínicos aumentados de tamaño.
IMPRESIÓN: Pequeños nódulos pulmonares de naturaleza indeterminada. Atelectasias lineales en segmento medio y lingula.